Descripción de hallazgos: Árbol tráqueo-bronquial principal permeable. No se observa imágenes de condensación. Nódulos pulmonares bilaterales menores de hasta 4 mm, sin cambios de tamaño con respecto a estudio previo. No han aparecido nuevos nódulos pulmonares. Superficies pleurales y pericardio sin alteraciones. Corazón de tamaño normal. Grandes vasos mediastínicos de trayecto y calibre normales. Ateromatosis cálcica aórtica leve. No se observa linfonodos mediastínicos aumentados de tamaño. Esqueleto torácico sin lesiones traumáticas ni infiltrativas.
Impresión diagnóstica: Pequeños nódulos pulmonares sin variación Ateromatosis cálcica aórtica leve.